HALLAZGOS: Árbol traqueo-bronquial principal permeable. Se observan múltiples condensaciones y opacidades en vidrio esmerilado parcheadas centrales y periféricas que comprometen el lóbulo superior, medio e inferior derecho, asociado a engrosamiento septal liso de predominio en lóbulo superior dando morfología en empedrado. Condensación atelectásica basal inferior derecha, con broncograma aéreo. Derrame pleural leve a derecha y laminar a izquierda. Corazón de tamaño normal. Grandes vasos mediastínicos de trayecto y calibre normales. Múltiples linfoadenopatías prevasculares, subaorticas y paratraqueal derechas de hasta 12 mm. Esqueleto torácico sin lesiones infiltrativas. Signos de osteocondrosis dorsal multisegmentaria.
IMPRESIÓN: Condensaciones multifocales asociadas a signos de edema en el campo pulmonar derecho, condensación atelectásica basal izquierda. Derrame pleural leve bilateral. Adenopatías mediastínicas.